DESCRIPCIÓN DE HALLAZGOS: Aorta torácica de trayecto y calibre normal. Vasos supraaórticos sin alteraciones. No se observa imagen de disección ni hematoma intramural. Arteria pulmonar de calibre normal. Árbol tráqueo-bronquial principal permeable. Nodulo de 3,4 mm en el segmento apicoposterior del lobulo superior izquierdo. No se observa derrame pleural. No se observa linfonodos mediastínicos aumentados de tamaño. Remanente de tejido timico en mediastino anterior Corazón de tamaño normal.
IMPRESIÓN DIAGNÓSTICA: Examen sin hallazgos patológicos en aorta torácica. Pequeño nódulo pulmonar de naturaleza indeterminada.